Informe de TC de tórax
Hallazgos: Árbol traqueo-bronquial principal permeable. No observo imágenes de condensación. Persisten sin cambios los nódulos sólidos ubicados en el LSD de 6 mm (imagen 73, serie 1) y en el LII (imagen 132). Otro nódulo sólido en el segmento anterior LSD de 4 mm, tampoco presenta variaciones. No han aparecido nuevos nódulos. Tampoco ha variado el moderado enfisema paraseptal y centrolobulillar de predominio en ambos lóbulos superiores. Superficies pleurales y pericardio sin alteraciones. Corazón de tamaño normal. Grandes vasos mediastínicos de trayecto y calibre normales. No se observa linfonodos mediastínicos aumentados de tamaño. Esqueleto torácico sin lesiones traumáticas ni destructivas.
Impresión: Nódulos pulmonares de naturaleza indeterminada, sin cambios respecto a controles previos. Moderado enfisema paraseptal y centrolobulillar, sin variaciones.